TC de tórax

Descripción de hallazgos:
Examen técnicamente adecuado, con buena opacificación de la arteria pulmonar y sus ramas. Presenta defecto de llene endoluminal en árbol pulmonar compatibles con trombos, en la arteria del segmento basal anterior, del basal lateral y del basal posterior del lóbulo inferior derecho y de rama segmentaria para el lóbulo medio. No se observan defectos de llenado en la arteria pulmonar izquierda ni sus ramas que sugieran trombosis. Tronco de la arteria pulmonar mide 23 mm. de diámetro. Relación VD / VI menor a 1, ambos valores en rango normal. Grandes vasos mediastínicos sin alteraciones presenta algunas calcificaciones aórticas marginales. Algunos linfonodos mediastínicos paratraqueales, periesofágicos, en ventana aortopulmonar y paracardiacos, menores de 10 mm. Corazón de tamaño normal. Relaciòn ventrículo derecho ventrículo izquierdo menor a uno. Se observan calcificaciones de válvula aórtica y mitral. Superficies pleural y pericárdico sin alteraciones. Arbol tráqueo bronquial principal permeables. No hay imagen de condensación. Presenta nódulos sólidos en lóbulo medio que mide 3 mm imagen 155. y en el lóbulo superior derecho que mide 3.5 mm Imagen 92. Se observa leve cantidad de imágenes reticulares inter e intralobullillar periférico de predominio en lóbulos inferiores, con leve compromiso anterior y mayor hacia posterior. Presentan múltiples imágenes quísticas de pared no perceptible de ubicación centro-lobulillares y parasagitales de predominio en lóbulo superiores. Esqueleto torácico con algunas imágenes de compromiso degenerativo. Engrosamiento parietal gastrico asociado a adeniopatias del ligamento gastrohepatico y hepatoduodenal. Aumento de atenuación omental que impresiona extensión secundaria- Lesión focal hipervascular de 14 mm en el segmento hepàtico VIII. Imagen hipodensa de 14 mm. Ubicado en tercio medio de riñón izquierdo.

Impresión:
Signos de tromboembolismo pulmonar agudo que compromete arterias segmentarias para el segmento basal anterior, basal lateral y basal posterior de lóbulo inferior derecho y lobar para el lóbulo medio, sin signos de sobrecarga del ventrículo derecho Las opacidades pulmonares reticulares periféricas pudieran traducir enfermedad intersticial pulmonar difusa con fibrosis inicial. Enfisema paraseptal y centro lobulillar difuso. Nódulos pulmonares sólidos de naturaleza indeterminada. Valvulopatía aórtica y mitral. Ateromatosis aórtica. Engrosamiento parietal gastrico asociado a adeniopatias del ligamento gastrohepatico y hepatoduodenal. Y a lesion hipervascular en el segmento hepático VIII. Aumento de atenuación omental que pueden traducir carcinomatosis peritoneal. Pequeña lesión hipodensa renal izquierda de indeterminada.